TC de tórax
Hallazgos: Tráquea y bronquios permeables, de calibre conservado. Secreciones en la tráquea. Signos de enfermedad pulmonar intersticial con algunos elementos de fibrosis en los lóbulos inferiores caracterizados por opacidades lineales e interfases irregulares asociado a bronquiectasias por tracción y panalización. Opacidad nodular en el lóbulo inferior izquierdo de 8.5 mm. de diámetro (imagen 125). No se observa derrame pleural. Grandes vasos del mediastino de trayecto y calibra conservado. Arterio-esclerosis aórtica. Corazón de tamaño normal. Linfonodos hiliares y mediastínicos sin alteraciones. En región inferior del esófago se observa disminución de calibre, pérdida de definición del lumen con el esófago proximal distendido y con líquido en su interior. Parece existir un engrosamiento parietal asimétrico a este nivel. No se observan adenopatías hiliares o mediastínicas. No se observan lesiones óseas.
Impresión diagnóstica: Signos de enfermedad pulmonar intersticial con elementos de fibrosis. Estenosis en el tercio inferior del esófago torácico. Arterioesclerosis aórtica.